Descripción de hallazgos:
Vía aérea principal permeable, con tubo traqueal a 17 mm de la carina. Aparición de múltiples focos de condensación peribroncovasculares en todos los lóbulos pulmonares, de predominio superior y mayor en el lóbulo superior izquierdo. Se asocian a numerosos opacidades acinares bilaterales con atenuación en vidrio esmerilado. Persistencia de la lesión cavitada en la língula, de tamaño de mayor tamaño que en el estudio previo. Las opacidades nodulares del lóbulo medio actualmente corresponden a un foco de condensación Moderado derrame pleural bilateral no loculado, de mayor cuantía. Atelectasia parcial de los lóbulos inferiores, de mayor magnitud. Corazón de tamaño normal. No se observa derrame pericárdico. Aorta, vasos arteriales supraaórticos y arteria pulmonar permeables y de calibre normal. Oclusión crónica del aspecto distal de la vena yugular interna izquierda, sin cambios. Adenopatías cervicales inferiores izquierdas, de similar tamaño. Ha aparecido una adenopatía hiliar derecha de 10 mm. No se observa aparición de lesiones óseas de aspecto agresivo. Fracturas costales bilaterales conocidas. Tiroides levemente aumentada tamaño, sin cambios. Catéter de hemodiálisis yugular izquierdo con extremo distal en vena cava superior. Sendos catéteres venosos centrales de inserción periférica, el izquierdo con su extremo distal en vena innominada y el derecho en vena cava superior. Sonda gástrica con extremo distal en el cuerpo. Edema del tejido celular subcutáneo de la pared torácica.

Impresión:
Extensos focos de ocupación del espacio aéreo bilateral que impresionan de origen infeccioso. Los nódulos acinares pueden estar en el mismo contexto o corresponder a algún grado de edema. Moderado derrame pleural bilateral, de mayor cuantía. Atelectasia parcial pasiva de los lóbulos inferiores. Adenopatías cervicales inferiores izquierdas e hiliar derecha.